Informe de TC de tórax
Hallazgos: Árbol tráqueo-bronquial principal permeable. Grandes vasos mediastínicos de trayecto y calibre normal. Pulmones bien insuflados, sin imágenes de condensación. Nódulo de 3,6 mm en segmento basal lateral del LII. No se observa derrame pleural. No se observa linfonodos mediastínicos aumentados de tamaño. Corazón de tamaño normal. Quiste renal derecho. Bazo accesorio. Nódulo tiroideo izquierdo de 1,8 cm.
Impresión: Nódulo indeterminado del LII. Nódulo tiroideo.